TC de tórax
Descripción de hallazgos: Árbol traqueo-bronquial principal permeable. No se observa imágenes de condensación ni nódulos sospechosos. Nódulos calcificados bilaterales de hasta 3 mm, benignos. No se observa derrame pleural. Pericardio sin alteraciones. Corazón de tamaño normal. Grandes vasos mediastínicos de calibre y trayecto conservados. El tronco de la arteria pulmonar mide 18 mm de diámetro, y la aorta ascendente 31 mm. Placas parietales calcificadas aórticas. No se observa linfonodos mediastínicos aumentados de tamaño. Esqueleto torácico sin lesiones traumáticas ni infiltrativas evidentes. La adquisición en espiración no demostró atrapamiento aéreo significativo.
Impresión diagnóstica: Ateromatosis aórtica. No se demostró signos tomográficos de hipertensión pulmonar.